TC DE TÓRAX
HALLAZGOS: Examen técnicamente adecuado, con buena opacificación de la arteria pulmonar y sus ramas. No se observan defectos de llene en el árbol arterial pulmonar compatibles con trombos. Tronco de la arteria pulmonar de 27 mm de diámetro. Aumento del tamaño cardiaco, con predominio de la aurícula derecha, que se asocia a reflujo del medio de contraste a vena cava inferior y venas suprahepáticas. Relación VD/VI < 1. Calcificaciones coronarias. Stent coronario. Grandes vasos mediastínicos de calibre conservado. Escasa ateromatosis en el arco aórtico y aorta descendente. No se observan linfonodos mediastínicos aumentados de tamaño. Superficies pleurales y pericardio sin alteraciones. Árbol traqueo-bronquial principal permeable. No se observan imágenes de condensación ni nódulos sospechosos. Esqueleto torácico sin lesiones traumáticas ni infiltrativas evidentes. Bocio. Espondilosis dorsal.
IMPRESIÓN: Examen sin evidencias de tromboembolismo pulmonar. Aumento del tamaño cardiaco asociado a reflujo del medio contraste a la vena cava inferior y venas suprahepáticas que podría estar en contexto insuficiencia cardíaca. Ateromatosis aórtica y coronaria Bocio.